INFORME DE TC DE TÓRAX

HALLAZGOS:
Árbol traqueobronquial permeable. No se observa solución de continuidad de la pared traqueal mediante este método de estudio. Leve cantidad de burbujas de gas en mediastino anterior y región epipericárdica derecha, que se extiende desde la región cervical. Se asocia a aumento de atenuación del tejido adiposo, sin identificar colecciones propiamente tales ni linfonodos mediastínicos aumentado de tamaño. No se onservan focos de condensación. Atelectasias subsegmentarias en ambos lóbulos inferiores y língula. Discreto realce de la pleura mediastínica adyacente a los cambios inflamatorios en mediastino anterior, asociado a leve engrosamiento liso de los septos, posiblemente por contigüidad. Corazón de tamaño normal. Tenues calcificaciones en vasos coronarios. Leve derrame pericárdico. No se observa derrame pleural significativo. Grandes vasos mediastínicos de trayecto y calibre conservado. Esqueleto torácico sin lesiones destructivas.

IMPRESIÓN DIAGNÓSTICA:
Cambios de aspecto inflamatorio infeccioso en mediastino anterior y leve neumomediastino. Leve derrame pericárdico. Ateromatosis de vasos coronarios. Atelectasias subsegmentarias bilaterales.